Informe de TC de tórax
Descripción de hallazgos: Árbol traqueo-bronquial principal permeable. Pulmones sin imágenes de condensación ni nódulos sólidos. Opacidad nodular en vidrio esmerilado peribronquial en el segmento anterior del lóbulo superior derecho de 5 mm (imagen 67), previamente media 7 mm. Superficies pleurales y pericardio sin alteraciones. Corazón de tamaño normal. Calcificaciones en vasos coronarios.. Grandes vasos mediastínicos de trayecto y calibre normales. No se observan linfonodos mediastínicos aumentados de tamaño. Esqueleto torácico sin lesiones infiltrativas. Espondilosis dorsal.
Impresión diagnóstica: Pequeño opacidad nodular en vidrio esmerilado de menor tamaño, inespecífica. Ateromatosis coronaria.